INFORME DE TC DE TÓRAX

HALLAZGOS:
Árbol tráqueo-bronquial principal permeable. Grandes vasos mediastínicos de trayecto y calibre normal. Pulmones bien insuflados, sin imágenes evidentes de condensación. Múltiples nódulos pulmonares bilaterales (a lo menos 20) de aspecto sólido, algunos con atenuación en vidrio esmerilado distribuidos al azar por todos los segmentos, los mayores en el segmentos basales, de 11 mm. a derecha y de 14 mm. a izquierda. No se observa derrame pleural. No se observa linfonodos mediastínicos aumentados de tamaño. Corazón de tamaño normal. Vía venosa, con su extremo distal en vena cava superior. Tiroides aumentada de tamaño, con dos nódulos a izquierda, el mayor de 20 mm.

IMPRESIÓN DIAGNÓSTICA:
Múltiples nódulos pulmonares bilaterales compatibles con metástasis. Nódulos tiroideos izquierdos.